TC de tórax
Hallazgos: Al comparar con estudio anterior han aumentado las opacidades de relleno alveolar y vidrio esmerilado presentes en estudio previo y se ha agregado dilatación bronquial y algunas imágenes sugerentes de organización en las regiones basales. Imágenes de panalización basal sin cambios. No se observan nódulos sospechosos. No se observa derrame pleural. Grandes vasos mediastínicos y corazón sin variaciones. Linfonodos mediastínicos sin cambios. IMPRESIOIN TOMOGRÁFICA: Aumento del compromiso alveolar bilateral al comparar con estudio previo, que puede estar en contexto de exacerbación-agudización de su enfermedad intersticial.